Tomografía computada de tórax
Hallazgos: Árbol traqueo-bronquial principal permeable. Pulmones sin imágenes de condensación ni nódulos mayores de 2 mm. El pequeño nódulo de 2 mm del lóbulo medio (imagen 148) y de morfología poligonal que puede corresponder a un linfonodo, no muestra cambios. Superficies pleurales y pericardio sin alteraciones. Corazón de tamaño normal. Grandes vasos mediastínicos de trayecto y calibre normales. Placas ateromatosas hipodensas aórticas, más abundantes en segmento descendente. No se observan linfonodos mediastínicos aumentados de tamaño. Esqueleto torácico sin evidencia de lesiones traumáticas ni destructivas. Cambios degenerativos multisegmentarios. Reservorio de quimioterapia en región pectoral derecha, con catéter con extremo distal en vena cava superior.
Impresión: Estudio sin evidencia diseminación torácica de primario conocido. Pequeño nódulo derecho, estable. Ateromatosis aórtica.